TC DE TÓRAX

DESCRIPCIÓN DE HALLAZGOS:
Árbol traqueo bronquial principal permeable. Imágenes aisladas de enfisema paraseptal y centrolobulillar. Imágenes lineales de aspecto residual en el segmento basal posterior del lobulo inferior izquierdo. Opacidad en vidrio esmerilado focal en el lóbulo medio y segmento lingular inferior de aspecto inespecífico. No se identifica nódulos pulmonares. Las estructuras vasculares mediastínicas no presentan alteraciones. Calcificaciones en arterias coronarias y aorta. Cámaras cardiacas de tamaño normal.